INFORME DE TC DE TÓRAX

DESCRIPCIÓN DE HALLAZGOS:
Árbol tráqueo bronquial principal permeable. Pulmones hipoinsuflados. No se identifica focos de condensación ni nódulos. No se identifica neumotórax ni derrame pleural. No se identirfica derrame pericárdico. Corazón de tamaño normal. Grandes vasos mediastínicos de calibre y trayecto normal. No se identifica linfonodos mediastínicos aumentados de tamaño. No se identifica lesiones óseas traumáticas ni destructivas.

IMPRESIÓN:
Examen sin hallazgos sugerentes de diseminación en el tórax.